Descripción de hallazgos:
Árbol tráqueo-bronquial principal permeable. Grandes vasos mediastínicos de trayecto y calibre normal. Finas imágenes lineales de aspecto residual en el lobulo superior izquierdo. Tenues densidades centrolobulillares mal definidas en el lobulo superior izquierdo. Nodulo subpleural de 4 mm en el segmento superior del lobulo inferior izquierdo. No se observa derrame pleural. No se observa linfonodos mediastínicos aumentados de tamaño. Corazón de tamaño normal.

Impresión:
Pequeño nódulo pulmonar de naturaleza indeterminada en el lobulo inferior izquierdo, posiblemente benigno. Las densidades centrolobulillares del lobulo superior izquierdo pueden corresponder a un cuadro infeccioso en evolución.